Informe de TC de tórax

Hallazgos:
Examen técnicamente adecuado, con buena opacificación de la arteria pulmonar y sus ramas. No se observan defectos de llene en el árbol arterial pulmonar compatibles con trombos. Tronco de la arteria pulmonar de 26 mm de diámetro. Cámaras cardiacas de tamaño conservado, con relación VD/VI < 1. Pequeñas calcificaciones en el plano valvular aortico. Grandes vasos mediastínicos sin alteraciones. No se observan linfonodos mediastínicos aumentados de tamaño. Superficies pleurales y pericardio sin alteraciones. Árbol traqueo-bronquial principal permeable, con secreciones escasas en la tráquea. Leve enfisema centrolobulillar de predominio en LSD. Imágenes de retículo intralobulillar en las posiciones de declive de ambos lóbulos inferiores, probablemente por fenómeno hipoventilatorio. No se observa imágenes de condensación ni nódulos mayores de 5 mm. Esqueleto torácico sin lesiones destructivas. Aumento de densidad a nivel de los cuerpos vertebrales T11 y T12, inespecífico.

Impresión diagnóstica:
Examen sin evidencias de tromboembolismo pulmonar. Leve enfisema pulmonar.